Tomografía computada de tórax

Hallazgos:
Arbol braqueobronquial principal permeable. En el parénquima pulmonar llama la atención la presencia de moderado enfisema de distribución paraseptal y predominio en lóbulos superiores. Atelectasia pasiva de ambos lóbulos inferiores. Derrame pleural bilateral de leve a moderada cuantía, mayor a izquierda. Ascenso de asa de colon en ubicación retroesternal, observándose la anastomosis proximal a nivel infratiroideo, lateralizado a derecha, advirtiéndose una extensa colección de gas en relación a esta anastomosis, por la que ingresa una sonda de fino calibre, que tiene su extremo distal dirigido hacia el abdomen. Adyacente al trayecto retroesternal de esta asa ascendida hay varias láminas de líquido y gas. Aumento difuso de la densidad del tejido adiposo mediastínico, que pudiera guardar relación con cambios post quirúrgicos o ser de origen inflamatorio. Drenaje mediastínico subcifoideo con su extremo distal anterior al arco aórtico. Aorta y arteria pulmonar de calibre normal. Vía venosa central por vía yugular interna derecha con extremo distal a nivel de la cava superior. No se observa neumotórax. Moderada cantidad de gas en relación a esternotomía media.

Impresión diagnóstica:
Control de ascenso de colon, advirtiéndose colecciones hidroaéreas a nivel de la anastomosis cervical y otras de menor tamaño en el trayecto retroesternal del asa ascendida. Derrame pleural bilateral, con condensación atelectásica de ambos lóbulos inferiores.